Hallazgos: Árbol traqueo-bronquial principal permeable. Pulmones bien insuflados. No se observa imágenes de condensación. Nódulos pulmonares con las mismas características que en estudio previo en ambos campos pulmonares, algunos de mayor tamaño que en examen anterior origen pero, dos nódulos del lóbulo medio de 4 mm, que previamente medían 2 mm. Los de mayor tamaño se encuentran en el segmento superior de LII (imagen 115) e segmento basal posterior de LID (imagen 203) de hasta 17 mm. No se observa derrame pleural ni pericárdico. Corazón de tamaño normal. Grandes vasos mediastínicos de calibre y trayecto normal. Ateromatosis aórtica y en ambas coronarias. Adenopatías hiliares bilaterales, la mayor a derecha de 32 x 31 mm hipervasculares de centro hipodenso, de mayor tamaño que en estudio previo. Adenopatía paratraqueal inferior derecha de mayor tamaño, mide 11 mm y medía 8 mm y adenopatía subcarinal de las mismas características, sin variación de tamaño. Espondilosis dorsal multisegmentaria. No se observa lesiones óseas traumáticas ni destructivas. Material de osteosíntesis en columna cervical inferior. Pequeñas imágenes osteoblásticas en escápula derecha y en apófisis transversa izquierda de T9, con aspecto de foco de enostosis.
Impresión: Control de nódulos pulmonares bilaterales, de tamaño aumentado respecto a examen previo. Adenopatías hiliares y mediastínicas de mayor de tamaño. Ateromatosis aórtica y coronaria.